TOMOGRAFÍA COMPUTADA DE TÓRAX
HALLAZGOS: Tráquea y bronquios permeables. Persisten los nódulos pulmonares visualizados en el estudio anterior sin cambios de morfología ni tamaño. No han aparecido otros nódulos. No se observan focos de condensación ni derrame pleural. Aorta torácica trayecto y calibre conservado. Placas de ateroma en la pared aórtica y arterias coronarias. Arteria pulmonar de calibre conservado. Corazón de tamaño normal. No se observan adenopatías mediastínicas o hiliares. Linfonodos cervicales inferiores y axilares normales. Estructura ósea sin lesiones destructivas o infiltrativas.
IMPRESIÓN: Nódulos pulmonares sin cambios.